Hallazgos: El árbol traqueobronquial principal permeable. En el parénquima pulmonar se confirma compromiso pulmonar difuso caracterizado por enfisema de distribución paraseptal, y formación de bulas hacia los lóbulos superiores; opacidades reticulares y en vidrio esmerilado, que se distribuyen preferentemente en los lóbulos inferiores, comprometiendo la periferia pulmonar, si bien hay áreas de compromiso peribroncovascular especialmente en el lóbulo inferior izquierdo. No hay panalización como hallazgo predominante. No observo nódulos ni masas pulmonares. No observo derrame pleural. Dilatación del esófago toracico, el cual presenta contenido líquido, sin evidente engrosamiento. Hay numerosos linfonodos paratraqueales inferiores y en ventana aortopulmonar, menores de 10 mm. Adenopatías en ambos hilios. Corazón de tamaño normal. Aorta y a. pulmonar de calibre normal.
Impresión: Enfermedad pulmonar difusa, patrón compatible con NSIP, asociada a moderado enfisema.